Hallazgos: Árbol traqueo-bronquial principal permeable. Pulmones bien insuflados. No se observan focos de condensación. Nódulo sólido de 3 mm (imagen 225) de contorno irregular en segmento basal lateral de lóbulo inferior izquierdo. No se observan otros nódulos mayores a 4 mm. Superficies pleurales y pericárdica sin alteraciones. Corazón de tamaño normal. Grandes vasos de calibre y trayecto normales. No se observan linfonodos mediastínicos aumentados de tamaño. Espondilosis dorsal incipiente. Esqueleto torácico sin lesiones óseas traumáticas ni destructivas. Nódulo de 28 x 18 mm, heterogéneo con áreas centrales de menor realce, ubicado en relación a la pared anterior de la tráquea, en el área de proyección del istmo, de contornos bien delimitados, que desplaza los planos vecinos sin hallazgos sugerentes de infiltración. Nódulo mamario izquierdo de 7 mm.
Impresión diagnóstica: Nódulo pretraqueal que debe corresponder a una recidiva local de su enfermedad. Pequeño nódulo pulmonar izquierdo de naturaleza indeterminada. Pequeño nódulo mamario izquierdo.